Informe de TC de tórax
Hallazgos: Los diámetros de la aorta son los siguientes: · Anillo valvular : 34 mm. · Porción sinusal: 44 mm. · Unión sinotubular: 40 mm. · Aorta ascendente: 42 mm. · Istmo aórtico: 35 mm. · Aorta descendente proximal: 38 mm. · Aorta supradiafragmática: 38 mm. · Aorta infradiafragmática: 33 mm. Gruesas calcificaciones en la válvula aórtica. Calcificaciones parietales en aorta y arterias coronarias. Aumento de tamaño del ventrículo izquierdo. El tronco de la arteria pulmonar principal mide 33 mm, la rama derecha 29 mm y la rama izquierda 27 mm. Linfonodos mediastínicos de tamaño normal. Tráquea y bronquios permeables. Enfisema pulmonar centrolobulillar y paraseptal mayor en los lóbulos superiores. Atelectasia parcial, cicatricial del lóbulo inferior izquierdo con bronquiectasias. Nódulo de 5 mm en el segmento posterior del lóbulo inferior derecho.
Impresión: · Dilatación de la raíz aórtica y de la aorta ascendente. · Ateromatosis aórtica y de arterias coronarias. · Dilatación del ventrículo izquierdo. · Dilatación de la arteria pulmonar · Enfisema pulmonar. · Atelectasia parcial cicatricial del lóbulo inferior izquierdo. · Pequeño nódulo pulmonar derecho inespecífico.